HALLAZGOS:
Arbol tráqueo bronquial principal permeable. Pulmones adecuadamente insuflados, sin imágenes de condensación. Enfisema paraseptal en ambos lóbulos superiores y menor medida en segmentos superiores de ambos lóbulos inferiores que se asocia a tenues opacidades reticulares. No se observan nódulos pulmonares mayores de 4 mm. Superficies pleurales y pericardio sin alteraciones. Corazón de tamaño normal. Grandes vasos mediastínicos de trayecto y calibre normales. No se observan linfonodos mediastínicos de tamaño superior a los 10 mm Aparente engrosamiento parietal leve del esófago distal, que podría guardar relación a falta de distensión. Hernia hiatal por deslizamiento, de unos 4 cm al momento del examen. Esqueleto torácico sin lesiones traumáticas ni destructivas.

IMPRESIÓN DIAGNÓSTICA:
Hernia hiatal. Leve enfisema pulmonar paraseptal.